TC DE TÓRAX
DESCRIPCIÓN DE HALLAZGOS: Árbol traqueo-bronquial principal permeable. Pulmones adecuadamente insuflados, sin imágenes de condensación. Cambios apicales derechos de aspecto cicatricial. Nódulo de 2 mm calcificado en segmento superior de língula, benigno. Escasas opacidades en vidrio esmerilado la región basal posterior derecha, inespecíficas. Superficies pleurales y pericardio sin alteraciones. Corazón de tamaño normal. Leve cantidad líquido pericárdico Grandes vasos mediastínicos de trayecto y calibre conservado. Placas de ateroma en la pared aórtica. No se observan adenopatías hiliares o mediastínicas. No se observan lesiones óseas traumáticas ni destructivas. Clips quirúrgicos en la mama derecha.
IMPRESIÓN DIAGNÓSTICA: Examen sin hallazgos sugerentes de diseminación en el tórax. Ateromatosis aórtica.